Descripción de hallazgos:
Tráquea y bronquios fuentes permeables. Contenido con densidad de partes blandas de los bronquios para ambos lóbulos inferiores. Atelectasia - Condensación en segmentos basales del lóbulo inferior derecho y lóbulo inferior izquierdo. Múltiples áreas en vidrio esmerilado con engrosamiento septal, con patrón en empedrado de predominio periférico en todos los lóbulos. No observa derrame pleural ni neumotórax. Adenopatía paratraqueal derecha superior de hasta 10 mm. Corazón aumentado de tamaño, secundario a dilatación biauricular. No se observa derrame pericárdico. Ateromatosis de vasos coronarios. Cambios degenerativos de columna vertebral. Fractura por aplastamiento de cuerpos vertebrales T11 y T12. Nódulos hipodensos en el lóbulo tiroideo izquierdo, de hasta 5 mm.

Impresión:
Hallazgos descritos son sugerentes de neumonía por covid. Adenopatía paratraqueal derecha. Cardiomegalia. Ateromatosis aorto coronaria. Nódulos tiroideos. Fractura por aplastamiento de cuerpos vertebrales T11 y T12.